TC DE TÓRAX

DESCRIPCIÓN DE HALLAZGOS:
Aorta torácica de calibre y trayecto conservados en todos sus segmentos. No se identifican signos de disección. A nivel infrarrenal se identifica una placa ateromatosa mixta ulcerada de aproximadamente 18 mm de longitud. También se aprecian otras placas ateromatosas cálcicas extrínsecas a nivel del cayado y aorta descendente, sin signos de complicación aguda. Dilatación del tronco de la arteria pulmonar, mide 35 mm. Porciones visibles de los vasos supraaórticos, tronco celíaco y arteria mesentérica superior se encuentran permeables, con algunas placas cálcicas proximales que no determinan estenosis significativas. La arteria renal derecha presenta una placa cálcica en su tercio proximal que determina estenosis de aproximadamente un 50%. Dos arterias renales a izquierda. La más cefálica presenta una placa cálcica proximal, no significativa. Leve enfermedad ateromatosa de las arterias ilíacas comunes y de la las arterias ilíacas internas, las que se encuentran permeables hacia distal. Arterias femorales permeables, sin placas significativas. Tráquea y bronquios principales permeables. Parénquima pulmonar bien insuflado. Se observa un fino retículo subpleural, periférico, con predominio en ambas bases. No se identifican bronquiectasias, vidrio esmerilado ni condensaciones. Nódulo de 4 mm en el segmento medial del lóbulo medio (imagen 134). Corazón de tamaño normal. Ateromatosis coronaria. No se identifica derrame pericárdico. Leve dilatación de la vía biliar extrahepática, el colédoco mide hasta 13 mm. No se identifica la vesícula biliar. Riñones asimétricos, el izquierdo de menor tamaño y grosor parenquimatoso. Presentan quistes corticales, de aspecto simple. No se identifica nefrolitiasis, hidronefrosis ni colecciones perirrenales. Resto del estudio de aspecto normal, sin hallazgos relevantes que consignar.

IMPRESIÓN:
Placa ateromatosa mixta infrarrenal de aspecto ulcerado. Enfermedad ateromatosa difusa de la aorta toráco abdominal, de los principales vasos viscerales, y arterias ilíacas. Ateromatosis coronaria. Dilatación del tronco de la arteria pulmonar, sugerente de hipertensión pulmonar. Leve retículo subpleural de predominio periférico y basal que sugiere enfermedad intersticial con elementos de fibrosis. Evaluar dirigidamente. Nódulo del lóbulo medio, inespecífico. Se sugiere control.